Tomografía computada de tórax

Hallazgos:
Árbol traqueo-bronquial principal permeable. Leve engrosamiento bronquial difuso. Persiste un compromiso intersticial bilateral caracterizado por aumento atenuación en vidrio esmerilado retículo de predominio inferior, más acentuado que en el estudio previo es de del 29 de junio. Disminución significativa la condensación del segmento posterior del lóbulo superior derecho, actualmente se observa una pequeña condensación periférica a este nivel. Algunos nódulos pulmonares bilaterales sin cambios de tamaño respecto a estudio del 29/06/2018, a modo ejemplo, un nódulo sólido intrapulmonar de 6 mm en el segmento anterior del lóbulo superior derecho (imagen 104), de similar tamaño y morfología. No ha aparecido nuevos nódulos pulmonares. Superficie pleural y pericardio sin alteraciones. Corazón y grandes vasos sin cambios. Linfonodos hiliares y mediastínicos de tamaño normal. No se identifican lesiones óseas traumáticas ni destructivas. Leves cambios degenerativos de la columna dorsal. Reservorio de catéter en hemitórax superior derecho con extremo en vena cava superior.

Impresión diagnóstica:
Nódulos pulmonares conocidos, estables en tamaño. Enfermedad pulmonar intersticial más acentuado que en estudio previo de junio.